TOMOGRAFÍA COMPUTADA DE TÓRAX

HALLAZGOS:
Árbol traqueo bronquial principal permeable. No se observa focos de condensación. Mínimo enfisema centrolobulillar. Nódulo sólido de base pleural de 6 mm en el segmento superior del lóbulo inferior izquierdo (imagen 131), sin cambios. Superficies pleurales y pericardio sin alteraciones. Corazón de tamaño normal. Grandes vasos mediastínicos de trayecto y calibre normales. Restos de tejido tímico en mediastino anterior, sin cambios. No se observa linfonodos mediastínicos aumentado de tamaño. Esqueleto torácico sin lesiones traumáticas ni infiltrativas.

IMPRESIÓN:
Nódulo pulmonar izquierdo estable.